Informe de TC de tórax

Descripción de hallazgos:
Árbol traqueo-bronquial principal permeable. Múltiples imágenes parchadas bilaterales en vidrio esmerilado y leve engrosamiento septal. La distribución en el eje axial es central y periférica, y en el eje cráneo-caudal predomina en zona media y superior. Se asocian algunas áreas de patrón en empedrado hacia segmentos apicales izquierdos. Leve ascenso del hemidiafragma derecho. Superficies pleurales y pericardio sin alteraciones. Corazón de tamaño conservado. Grandes vasos mediastínicos de trayecto normal. Dilatación del tronco de la arteria pulmonar, mide 32 mm. No se observan linfonodos mediastínicos aumentados de tamaño. Alteración difusa de la densidad ósea, asociada a aplastamiento en los cuerpos vertebrales T5, T6, T9, T11 y T12 y fracturas costales bilaterales. Aumento difuso de tamaño de la glándula tiroides. Contenido hiperdenso vesicular, que puede corresponder a barro biliar.

Impresión:
Vidrio esmerilado bilateral, que pueden ser de origen inflamatorio-infeccioso. Considerar dentro de los diagnósticos diferenciales infección por microorganismo oportunista. Aumento de calibre de la arteria pulmonar. Alteración ósea difusa, que impresiona en contexto de enfermedad de base. Bocio difuso.